TC de tórax
Hallazgos: Árbol traqueo-bronquial principal permeable. Se identifican bronquiectasias cilíndricas bilaterales de predominio en el lóbulo superior derecho, asociado a engrosamiento bronquial difuso con imágenes nodulares centrolobulillares distales sugerentes de impactación mucosa algunas con disposición en árbol en brote también predominantes en LSD. Algunas imágenes nodulares de condensación e imágenes en vidrio esmerilado parchado principalmente en el segmento posterior del LSD. No se observa dilatación de arterias bronquiales. Superficies pleurales y pericardio sin alteraciones. Cardiomegalia a expensas del crecimiento de cavidades ventriculares derechas. Stent en arteria coronaria derecha. Arteria pulmonar de calibre normal, mide 26 mm de diámetro. Ateromatosis cálcica aortica Grandes vasos mediastínicos de trayecto y calibre normales. No se observan linfonodos mediastínicos aumentados de tamaño. Esqueleto torácico sin lesiones traumáticas ni infiltrativas evidentes.
Impresión diagnóstica: Bronquiectasias bilaterales asociadas a signos de bronquiolitis infecciosa y focos neumónicos. Las áreas en vidrio esmerilado pueden corresponder a infección o sangre en el espacio aéreo. Cardiomegalia a expensas de cámaras derechas Ateromatosis cálcica aortica.